Informe de TC de tórax

Descripción de hallazgos:
Árbol traqueo-bronquial principal permeable. Pulmones adecuadamente insuflados, sin imágenes de condensación. Opacidad nodular mal definida ubicada en segmento anterior del lóbulo superior derecho, presenta disminución de su densidad, conservando su morfología y de similar tamaño respecto a estudio previo. Nódulos sólidos pulmonares de 5 mm en el segmento anterior del LSD (imagen 91), de 2 mm en el segmento lateral del lóbulo medio (imagen 165), de 3 a 5 mm en segmentos basales del lóbulo inferior derecho (imágenes 162, 181, 187, 209), sin cambios significativos respecto a estudio previo. No se observa otros nódulos pulmonares. Engrosamiento pleuroparenquimatoso biapical. No se observa derrame pleural. Corazón de tamaño normal. Grandes vasos mediastínicos de trayecto y calibre normales. Leve dilatación de arterias bronquiales hasta 2,6 mm. Escasas calcificaciones parietales en el origen de arteria subclavia izquierda. No se observa linfonodos mediastínicos aumentados de tamaño. Pequeño linfonodo paracardíaco derecho de 5 mm, sin cambios. Reservorio de quimioterapia en hemitórax derecho, con extremo distal en vena cava superior. Secuelas de fracturas costales anteriores bilaterales. No se observa lesiones óseas infiltrativas.

Impresión diagnóstica:
Pequeños nódulos pulmonares derechos de naturaleza indeterminada, sin cambios respecto a estudio previo. Disminución de densidad de la opacidad pulmonar focal del lóbulo superior derecho.